Tomografía computada de tórax
Hallazgos: No se observan focos pulmonares. Tráquea y bronquios principales permeables. Estructuras vasculares mediastínicas de trayecto y calibre normales. No se observa linfonodos mediastínicos aumentados de tamaño. Corazón de tamaño normal. Pericardio fino. Superficie pleural lisa.
Impresión: Sin hallazgos sugerentes de neumonia (Nota: este examen puede ser normal en etapas tempranas de la neumonía Covid 19)